INFORME DE TC DE TÓRAX

Antecedentes clínicos de Tu renal en etapificación. Hallazgos. Tráquea y bronquios de calibre normal. Nódulos pulmonares subpleurales de 6 mm en lóbulo medio, de 3 mm segmento basal lateral del lóbulo inferior derecho y de 6 mm en segmentos basal posterior del lóbulo inferior izquierdo. No se observa derrame pleural. Corazón de tamaño normal. Aorta de calibre y trayecto normales. No se identifica adenopatías en mediastino ni axilares. Alteración difusa de la densidad esqueleto torácico, destacando una lesión de la densidad en el aspecto posterior del cuerpo vertebral de T11 y otras lesiones escleróticas pequeñas en el tercio medio de las clavículas y en la cabeza humeral derecha. Calcificación renal izquierda de 9 mm.

IMPRESIÓN:
Nódulos subpleurales bilaterales, inespecíficos. Lesiones óseas escleróticas, de naturaleza indeterminada.